Hallazgos:
Vía aérea principal permeable. Pequeño traqueocele posterolateral derecho. No se observan focos de condensación. La opacidad peribroncovascular del segmento basal lateral del lóbulo inferior izquierdo ha aumentado de tamaño, conformando un nódulo sólido de 26 mm de diámetro máximo. Múltiples nódulos pulmonares de distribución aleatoria, algunos de ellos cavitados, dedistintos tamaños, que han aumentado significativamente en número y tamaño, algunas confluentes en el lóbulo inferior izquierdo Superficies pleurales y pericardio sin alteraciones. Grandes vasos mediastínicos de calibre conservado. Reservorio de quimioterapia en la zona celular subcutánea pectoral con extremo distal en vena cava superior. Corazón de tamaño normal. No se observan linfonodos mediastínicos aumentados de tamaño. No se observan lesiones óseas destructivas en el esqueleto torácico.

Impresión:
Nódulos pulmonares con significativo mayor compromiso que en estudio previo.